Tomografía computada de tórax

Descripción de hallazgos:
Vía aérea principal permeable, con algunas imágenes de impactación mucosa distal. No se observa imágenes de condensación. Persisten sin variaciones significativas los pequeños nódulos pulmonares en los segmentos anteriores de ambos lóbulos superiores y en el segmento lateral del lóbulo medio. No han aparecido otros nódulos. Atelectasias en banda en los segmentos superior y basales del lóbulo inferior izquierdo. No se observa derrame pleural ni pericárdico. Corazón de tamaño normal. Adenopatías paraesofágicas estables en número y tamaño. No se identifican nuevas adenopatías. Linfonodos calcificados paraaórticos, subcarinales e hiliares izquierdos. Reservorio de quimioterapia región pectoral izquierda con extremo distal del catéter en vena braquiocefálica izquierda, la que presenta signos de trombosis crónica similar a estudio anterior. El resto de los grandes vasos mediastínicos de calibre normal, permeables. Escasas placas calcificadas en el arco aórtico. Esqueleto torácico sin lesiones de aspecto agresivo evidentes. Dilatación del tercio medio del esófago torácico, similar a estudio previo.

Impresión:
Pequeños nódulos pulmonares bilaterales, sin variaciones significativas. Adenopatías paraesofágicas sin cambios. Resto estudio sin cambios.